Tomografía computada de tórax

Descripción de hallazgos:
Árbol tráqueo-bronquial principal permeable. Grandes vasos mediastínicos de trayecto y calibre normales, con algunas placas de ateroma calcificadas en aorta descendente. En el segmento apicoposterior del lóbulo superior izquierdo se observa una imagen de aproximadamente 54 x 29 x 37 mm, de aspecto lobulado, bien delimitada, en contacto con la superficie pleural, con densidad predominantemente líquida y algunas áreas sólidas y que corresponde a la ubicación de nódulo de 6 mm descrito en examen previo. Opacidades reticulares y en vidrio esmerilado en los segmentos posteriores de ambos lóbulos inferiores, asociadas a bronquiectasias y bronquiolectasias por tracción, mayor a izquierda. Nódulo de 4 mm en el segmento anterior del lóbulo superior derecho, de aspecto indeterminado. Nódulo subpleural de 5 mm en segmento apicoposterior izquierdo. No se observa derrame pleural ni neumotórax. Linfonodo subcarinal de 12 mm. Reservorio de quimioterapia en plano subcutáneo de la pared torácica anterior derecha, con catéter subclavio derecho, con extremo distal en vena cava superior. Corazón de tamaño normal.

Impresión diagnóstica:
Imagen sólido-quística en lóbulo superior izquierdo, compatible con implante secundario. Signos de enfermedad pulmonar intersticial ¿toxicidad por drogas?. Nódulo pulmonar derecho de aspecto indeterminado. Adenopatía subcarinal. Ateromatosis cálcica aórtica.